INFORME DE TC DE TÓRAX
DESCRIPCIÓN DE HALLAZGOS: Vía aérea central permeable. Pequeño traqueocele en tercio superior en pared posterior de 3 mm. Pulmones adecuadamente insuflados. No identifico focos de condensación ni nódulos sospechosos. Pequeño foco de vidrio esmerilado basal medial derecho inespecífico. Superficies pleurales lisas, no observo derrame pleural. Corazón de tamaño normal, sin derrame pericárdico. Grandes vasos mediastínicos de trayecto y calibre normales. No identifico adenopatías mediastínicas ni axilares. Espondilosis dorsal. Sin lesiones óseas de aspecto agresivo en esqueleto torácico. Quiste mamario izquierdo de 30 mm. Pequeña hernia hiatal sin signos de complicación. Esteatosis hepática. Clips quirúrgicos en lecho vesicular.
IMPRESIÓN: Pequeño foco de vidrio esmerilado del lóbulo inferior derecho inespecífico. Sin nódulos pulmonares sospechosos. Hernia hiatal.